HALLAZGOS:
Vía aérea central permeable. No se observa focos de condensación. Dos pequeños nódulos calcificados menores de 3 mm, benignos. No se observa nódulos sospechosos. Superficies pleurales sin alteraciones. Corazón de tamaño normal. No se observa derrame pericárdico. Grandes vasos mediastínicos permeables, de trayecto y calibre normales. No se observa adenopatías mediastínicas, hiliares ni axilares. Tampoco se identifica lesiones óseas traumáticas ni infiltrativas evidentes.

IMPRESIÓN:
Estudio sin evidencia de diseminación intratorácica del primario conocido.